Tomografía computada de tórax
Descripción de hallazgos: Vía aérea principal permeable. Opacidades reticulares periféricas bibasales, asociadas a vidrio esmerilado y algunos focos de relleno alveolar peribroncovasculares y de distribución perilobulillar, con algunas bronquiolectasias por tracción, que han aumentado respecto a examen previo, donde sólo se visualizaba fino retículo periférico. No se observa panalización. Pequeños nódulos pulmonares derechos calcificados, benignos. Nódulos sólidos de 3 mm en el segmento basal anterior del lóbulo inferior derecho (imagen 262) y de 7 mm en el segmento basal lateral del lóbulo inferior izquierdo (imagen 266), sin cambios. No han aparecido otros nódulos. Mínimo enfisema pulmonar paraseptal. No se observa derrame pleural. Grandes vasos mediastínicos permeables y de calibre conservado. Corazón aumentado de tamaño a expensas de las cámaras derechas. No se observa derrame pericárdico. Linfonodos subaórtico de 9 mm. No se observa linfonodos mediastínicos mayores de 10 mm. Cambios quirúrgicos de esófago - entero anastomosis. Esqueleto torácico sin lesiones destructivas.
Impresión: Nódulos pulmonares bilaterales de naturaleza indeterminada, estables. Signos enfermedad pulmonar intersticial, con progresión respecto a tomografía previa. Considerar daño secundario a drogas. Mínimo enfisema pulmonar. Cardiomegalia, con crecimiento de cámaras derechas.